Tomografía computada de tórax

Descripción de hallazgos:
Sepsis de foco desconocido, bacteriemia por pseudomona, cáncer de colon neuroendocrino operado el 5 de mayo de 2019. Se cuenta con Angiotc del 15 de mayo del presente año para comparar. Hallazgos Vía aérea principal permeable. No se observa focos de condensación. Bandas atelectásicas bibasales. Ha disminuido significativamente el derrame pleural bilateral, actualmente laminar. También han disminuido el derrame pericárdico, actualmente leve. Se ha hecho evidente una adenopatía paracardíaca derecha de 7 mm y adenopatías prevertebrales de hasta de 12 mm. Corazón y vasos del mediastino sin cambios. La masa sólida de realce heterogéneo axilar izquierda mide 33 mm, se acompaña de algunas adenopatías satélite. Se ha retirado la sonda enteral. Resto sin variaciones significativas.